TOMOGRAFÍA COMPUTADA DE TÓRAX
HALLAZGOS: Pulmones hipoinsuflados. Traquea y bronquios permeables. Opacidades hipoventilatorias basales posteriores bilaterales. No se observan focos de condensación ni nódulos. No se observa derrame pleural. Grandes vasos de trayecto y calibre normal. Corazón de tamaño normal. Pericardio sin alteraciones. Linfonodos mediastínicos e hiliares discretamente aumentados de tamaño.
IMPRESIÓN: Examen sin evidencias de neumonia. Discreto aumento de tamaño de linfonodos mediastínicos e hiliares.